Informe de TC de tórax

Descripción de hallazgos:
Vía aérea principal permeable. Leve engrosamiento de paredes bronquiales y en leve dilatación bronquial en el lóbulo medio, asociado a pequeñas opacidades nodulares centrolobulillares en los lóbulos inferiores, periféricas. No se observa imágenes de condensación. Bandas parenquimatosas apicales bilaterales, de aspecto residual. Tenue opacidad en vidrio esmerilado en segmento basal anteromedial del LII, inespecífica. Nódulos pulmonares bilaterales de hasta 3 mm. Pequeños nódulos calcificados bilaterales, benignos. No se observan signos sugerentes de atrapamiento aéreo. Superficies pleurales sin alteraciones. Corazón de tamaño normal. Placas cálcicas en vasos coronarios. Leve engrosamiento pericárdico. Grandes vasos mediastínicos de trayecto y calibre normal. Ateromatosis en aorta descendente. No se observa linfonodos mediastínicos ni axilares aumentados de tamaño. Esqueleto torácico sin lesiones traumáticas ni infiltrativas evidentes.

Impresión:
Examen sin hallazgos sugerentes de enfermedad intersticial. Leves cambios inflamatorios bronquiales y de la vía aérea distal. Ateromatosis aortocoronaria.